TC de tórax
Hallazgos: Traquea de calibre conservado. Banda cicatricial en el lóbulo superior derecho, con aspecto de secuela por radioterapia, sin cambios. Ha disminuido el patrón de vidrio esmerilado en el LII, sin embargo se ha agregado condensación en la región media de este lóbulo. Persisten las opacidades de relleno alveolar basal. Ha aparecido un foco de opacidad en vidrio esmerilado en el segmento basal lateral del lóbulo inferior derecho. Derrame pleural izquierdo leve, de leve menor cuantía. No se observa neumotórax. Grandes vasos mediastínicos de trayecto y calibre normales. Corazón de tamaño normal. No se observan lesiones óseas destructivas. Mastectomía derecha. Prótesis mamaria sin cambios. A izquierda se esboza un nódulo mamario de 8 mm
Impresión: Extensa condensación y aumento de atenuación en vidrio esmerilado del lóbulo inferior izquierdo persistente, con aparición de foco de densidad en vidrio esmerilado del lóbulo inferior derecho, los que son sospechosos hemorragia alveolar. Derrame pleural izquierdo leve. Secuela actínica en el lóbulo superior derecho. Posible nódulo de mama izquierda.